Tomografía computada de tórax
Hallazgos: Vía aérea principal permeable. Se ha resuelto casi completamente la condensación excavadA del lóbulo inferior derecho, actualmente se observan cambios cicatriciales en el segmento basal medial del LID y dilatación bronquial focal. No han aparecido otros focos de condensación. Nódulo pulmonar en el segmento lateral del lóbulo medio de 3 mm (imagen 201). Pleura y mediastino sin alteraciones evidentes. Corazón de tamaño normal. Ateromatosis aórtica y coronaria. Grandes vasos mediastínicos de calibre y trayecto normal. No se observa linfonodos mediastínicos aumentados de tamaño. Esqueleto torácico sin lesiones traumáticas ni destructivas.
Impresión diagnóstica: Cambios cicatriciales basales derechos. Ateromatosis aorto coronaria.